Informe de TC de tórax

Descripción de hallazgos:
Se obtuvo buena representación del tronco y las ramas de la arteria pulmonar, la que es de calibre normal a nivel de su tronco principal, mide 23mm. No se observa defectos de llene sugerentes de trombos. Defecto de llene excéntrico en la primera porción de la arteria subclavia izquierda, con lumen filiforme en un segmento, hacia distal la arteria subclavia y vertebral izquierdas se observan permeables. Aumento de tamaño de linfonodos mediastínicos paratraqueales y paraaórticos hasta 21mm. Opacidades parenquimatosas focales bilaterales y masas pulmonares a derecha, algunas de contornos espiculados. Las de mayor tamaño, de base pleural, en el segmento anterior del lóbulo superior derecho de 32mm y en el segmento superior del lóbulo inferior derecho de 41mm aproximadamente. No se observa derrame pleural ni neumotórax. Corazón de tamaño normal. La relación entre el diámetro del ventrículo derecho y el ventrículo izquierdo es menor a 1. No se observa derrame pericárdico. Aorta torácica y segmentos visibles de la aorta abdominal de calibre conservado, permeable, con placas ateromatosas hipodensas parcialmente calcificadas.

Impresión:
Examen negativo para tromboembolismo pulmonar actual. Masas pulmonares bilaterales de predominio a derecha, asociado a la presencia de adenopatías mediastínicas. Considerar posibilidad de etiología infecciosa o neoplásica. Severa obstrucción de la primera porción de la arteria subclavia izquierda. Ateromatosis cálcica de la aorta torácica y abdominal.